TC de tórax

Descripción de hallazgos:
Banda parenquimatosa basal izquierda que corresponde a una lesión cicatricial o atelectásica. Leve engrosamiento pleural izquierdo adyacente. Ha regresado el derrame pleural derecho visible previamente. No se observan nódulos pulmonares sospechosos. Corazón y grandes vasos sin cambios. Disminución de tamaño de adenopatías mediastínicas e hiliares izquierdas p.ej. La adenopatía paraaórtica que medía 11 mm actualmente mide 8 mm y la adenopatía hiliar izquierda de mayor tamaño que medía 23 mm, mide 16 mm. La adenopatía cervical inferior izquierda que medía 16 mm, mide 12 mm. No se observan lesiones óseas.

Impresión:
Regresión del derrame pleural derecho. Disminución de tamaño de las adenopatías mediastínicas, hiliar izquierda y cervical inferior.